Informe de TC de tórax
Antecedentes: Síndrome consuntivo en estudio, sospecha de aortitis versus síndrome linfoproliferativo.
Hallazgos: Aorta torácica permeable y de calibre conservado, tortuosa, presenta algunas placas de ateroma parcialmente calcificadas en la porción descendente y en el arco. No se observa flap de disección, hematoma intramural ni cambios inflamatorios perivasculares. Troncos supraaórticos permeables y calibre normal en los orígenes. Tronco de la arteria pulmonar permeable y de calibre normal, así como sus ramas principales. Corazón de tamaño conservado, no se observa derrame pericárdico. No se identifica adenopatías mediastínicas, hiliares o axilares. No se observa derrame pleural. Superficie pleural lisa. Vía aérea principal permeable, con algunas secreciones en la tráquea. Leve engrosamiento parietal bronquial. Moderado enfisema pulmonar de predominio paraseptal, con algunas bulas apicales. No se observa condensaciones. Nódulo sólido periférico de 7 mm en el segmento posterior del lóbulo superior derecho (imagen 157), otro nódulo sólido de 6 mm en el segmento apicoposterior de lóbulo superior izquierdo (imagen 114). Nódulos calcificados en lóbulo medio y lóbulo inferior izquierdo, benignos. Esqueleto torácico sin lesiones infiltrativas o traumáticas.
Impresión: Nódulos pulmonares bilaterales de naturaleza indeterminada. Moderado enfisema pulmonar. Ateromatosis aórtica.